TC de tórax

Hallazgos:
Se logra adecuado contraste a nivel de arteria pulmonar y ramas segmentarias. No se observan defectos de llene sugerentes de trombos. Arteria pulmonar a nivel de la bifurcación de calibre normal. Cámaras cardiacas de tamaño normal, sin desviación de septo y con relación VD/VI menor a 1. Calcificación de la válvula mitral. Árbol tráqueo-bronquial principal permeable. Grandes vasos mediastínicos de trayecto y calibre normal. Ateromatosis cálcica aórtica, de vasos supra aórticos y coronarios. Atelectasia de segmentos basales bilaterales. Sutiles áreas de vidrio esmerilado parchados asociados a engrosamiento septal, en el contexto de congestión. Derrame pleural moderado bilateral mayor a derecha. No se observan linfonodos mediastínicos aumentados de tamaño. Ascenso diafragmático izquierdo. Sonda enteral con extremo distal infradiafragmático. Fracturas costales bilaterales múltiples de aspecto antiguo. Fractura de clavícula derecha conminuta, con signos de consolidación patológica.

Impresión:
Examen negativo para tromboembolismo pulmonar. Signos de edema pulmonar. Atelectasias basales bilaterales. Derrame pleural bilateral mayor a derecha. Ateromatosis aórtica, de vasos supra aórticos y coronarios. Signos de valvulopatía mitral. Fracturas costales múltiples y de clavícula derecha de aspecto antiguo.